Hallazgos:
Vía aérea principal permeable. No se observa focos de condensación. Opacidades reticulares pulmonares bilaterales, de predominio periférico y basal, asociadas a bronquiolectasias por tracción. No se observa panalización. Algunos nódulos pulmonares bilaterales menores de 4 mm. No se observa derrame pleural. Grandes vasos mediastínicos de calibre y trayecto conservados. Placas de ateroma calcificadas parietales aórticas y en troncos supraaórticos. Corazón de tamaño conservado. Extensas calcificaciones en plano valvular mitral y calcificaciones en arterias coronarias. Linfonodos mediastínicos de tamaño normal. Pequeña hernia hiatal por deslizamiento y hernias diafragmáticas posteriores bilaterales con contenido adiposo.

Impresión diagnóstica:
Signos de enfermedad pulmonar difusa con elementos de fibrosis, con patrón de posible UIP. Pequeños nodulos pulmonares bilaterales de naturaleza indeterminada. Ateromatosis cálcica aórtica, de troncos supraaórticos y de arterias coronarias.